Hallazgos:
Árbol tráqueo-bronquial principal permeable. No se observan imágenes de condensación ni nódulos sospechosos. Pequeño nódulo de 3 mm en segmento basal anterior del lóbulo inferior derecho (imagen 208),que no ha variado. Nódulo cisural menor, con aspecto de linfonodo intrapulmonar, sin cambios. Pequeño nódulo pulmonar calcificado en el lóbulo medio, benigno. Superficies pleurales y perifcardio sin alteraciones. No se observa derrame pleural. Corazón de tamaño normal. Grandes vasos mediastínicos de trayecto y calibre normales. Algunas calcificaciones aórticas. No se observa linfonodos mediastínicos aumentados de tamaño. Esqueleto torácico sin lesiones de carácter agresivo. Espondilosis dorsal. Reservorio de quimioterapia en región supraclavicular derecha, con el extremo distal del catéter en la unión cavo-atrial.

Impresión diagnóstica:
Pequeño nódulo pulmonar basal derecho, de naturaleza indeterminada, sin cambios. Ateromatosis aórtica.